TC de tórax

Descripción de hallazgos:
Árbol traqueo-bronquial principal permeable. Cambios postquirúrgicos de lobectomía inferior izquierda. Nódulos de hasta 3 mm en los segmentos anteriores de los lóbulos superiores, sin cambios (imágenes 85, 88 y 114). Nódulo calcificado en el segmento superior del LID de 3 mm, benigno. No han aparecido nuevos nódulos. Superficies pleurales y pericardio sin alteraciones. Mínima cantidad líquido pericárdico, sin cambios. Corazón de tamaño normal. Grandes vasos mediastínicos de calibre y trayecto sin alteraciones. No se observa linfonodos mediastínicos mayores de 10 mm. Esqueleto torácico sin lesiones traumáticas ni infiltrativas evidentes

Impresión:
Pequeños nódulos pulmonares bilaterales, estables. Resto sin cambios.